Hallazgos:
Árbol traqueobronquial principal permeable. Cicatriz parenquimatosa en el campo pulmonar izquierdo, sin engrosamiento asociados. Mínima cantidad de líquido en espacio pleural izquierdo, similar a estudio previo. No observo masas o nódulos pulmonares sospechosos. Pequeñas imágenes de impactación mucosa bronquial y nódulos calcificados en ambos campos, sin cambios. Corazón y grandes vasos de calibre y trayecto normal, calcificación moderada a severa de coronarias y la aorta torácica. No se demostró adenopatías hiliares o mediastínicas.

Impresión:
Sin evidencia de recidiva o diseminación torácica. Ateromatosis cálcica aortocoronaria.